TC DE TÓRAX

ANTECEDENTES: Estenosis aortica severa. INFORME DE ANGIOTOMOGRAFIA PARA TAVI AORTA TORACICA Grado de calcificación (0-3) Válvula aortica 3 Aorta ascendente 0 Arco aortico 3 Medición de raíz aortica Anillo valvular aortico (plano axial) Diámetro máximo de anillo 2,9 cm Diámetro mínimo de anillo 2,0 cm Perímetro 8,4 cm Área de anillo 4.25 cm2 Raiz aortica y aorta ascendente Seno de Valsalva 2,8 x 2,85. Diámetro mínimo unión sino-tubular 2,4 cm Diámetro máximo aorta ascendente 3,3 cm. Tronco coronario izq-anillo 0,88 cm Coronaria derecha-anillo 1,1 cm (Visualización insatisfactoria del origen de la arteria coronaria derecha, por lo que se sugiere estudio con angioTC gatillada) Angulo plano valvular-horizontal 46°. Arco aortico Grado de enfermedad 3 Placas moviles si ILIACAS DERECHO IZQUIERDO Diam min Calcio Tortuosidad Diam.min Calcio Tortuosidad Ostium iliaca común 7mm 70% No 8 mm 70% Si leve Iliaca común 9mm 70% No 7 mm 70% Si leve Iliaca externa 7mm No Si leve 8mm 0% No Femoral común 7mm 25% No 8mm 25% No AORTA ABDOMINAL Diámetro max Diámetro minimo 13 mm AAA No Grado de calcio 50% infrarrenal y 25% suprerrenal Estenosis renal mayor 50%: der/izq No Corazón aumentado de tamaño. Valvula aortica calcificada. Pericardio sin alteraciones. Pulmones adecuadamente insuflados. Nodulos pulmonares de aspecto sólido en segmento anterior del lóbulo superior izquierdo y segmento lateral del lóbulo inferior izquierdo, que miden hasta 4mm. Superficies pleurales lisas, sin derrame.

IMPRESIÓN DIAGNÓSTICA:
Ateroesclerosis aorta toracica y troncos supraaorticos y abdominales. Nodulos pulmonares solidos de aspecto inespecifico. Nota: Se sugiere complemento con AngioTAC gatillado para mejor evaluacion de origen de la arteria coronaria derecha.( sin costo para el paciente).